Informe de TC de tórax

Hallazgos:
Árbol traqueo-bronquial principal permeable. No se observa imágenes de condensación. Imagen ovalada de 4 mm ubicada en el segmento anterior del lóbulo superior derecho (Imagen 143), con características de linfonodo. No se observan nódulos sospechosos. Superficies pleurales y pericardio sin alteraciones. Corazón de tamaño normal. Grandes vasos mediastínicos de calibre y trayecto normales. Adenopatía paraesofagica, mide 10 mm. No se observan otros linfonodos aumentados de tamaño. Esqueleto torácico sin lesiones traumáticas ni infiltrativas evidentes. Pequeña imagen esclerótica en octavo arco costal posterior izquierdo, compatible con foco de enostosis. Engrosamiento parietal irregular en el aspecto anterior del tercio distal del esófago, que genera estenosis luminal. Pequeña hernia hiatal por deslizamiento.

Impresión:
Engrosamiento parietal concéntrico y asimétrico del esófago distal, que puede corresponder a una lesión neoplásica. Adenopatía paraesofágica.